TOMOGRAFÍA COMPUTADA DE TÓRAX

DESCRIPCIÓN DE HALLAZGOS:
Tráquea y bronquios principales permeables. Parénquima pulmonar parcialmente insuflado, con atelectasias lineales en lóbulos inferiores, lóbulo medio y língula. No observo nódulos pulmonares sospechosos. Las superficies pleurales, y pericardio no muestran alteraciones. Adenopatías periaórticas y paravertebrales derechas de hasta 10 mm. Adenopatías supraclaviculares izquierda de hasta 20 mm. En el esqueleto torácico no observo lesiones destructivas. Corazón y vasos mediastino de calibre y configuración normales.

IMPRESIÓN DIAGNÓSTICA:
Adenopatías supraclaviculares izquierdas, periaórticas y paravertebrales de aspecto neoplásico.